TC de tórax

Hallazgos:
Examen técnicamente adecuado, con buena opacificación de la arteria pulmonar y sus ramas. No se observan defectos de llene en el árbol arterial pulmonar compatibles con trombos. Tronco de la arteria pulmonar de 27 mm de diámetro. Cámaras cardiacas de tamaño conservado, con relación VD/VI < 1. Grandes vasos mediastínicos sin alteraciones. No se observan linfonodos mediastínicos aumentados de tamaño. Superficies pleurales y pericardio sin alteraciones. Árbol traqueo-bronquial principal permeable. Opacidades en vidrio esmerilado bibasale de distribución central y periférica. No se identifican focos de condensación. Aumento de tamaño del lóbulo tiroideo derecho. Esqueleto torácico sin lesiones.

Impresión diagnóstica:
Examen sin evidencias de tromboembolismo pulmonar. Opacidades en vidrio esmerilados bibasales, que puede estar en contexto inflamatorio-infeccioso. Patrón indeterminado para COVID-19. Aumento de tamaño de lóbulo tiroideo derecho.